TC de tórax
Descripción de hallazgos: Adecuada opacificación de la arteria pulmonar y sus ramas. No se identifican defectos de llene en el árbol arterial pulmonar que sugieran trombos. Tronco de la arteria pulmonar de 28 mm. Resto de los grandes vasos mediastínicos de trayecto y calibre normales. Cámaras cardíacas de tamaño conservado con relación VD/VI < a 1. No identifico derrame pericárdico. No se identifican adenopatías mediastínicas. Linfonodo axilar izquierdo calcificado de 7 mm. Vía aérea central permeable. Atelectasias subsegmentarias basales bilaterales de predominio izquierdo. No identifico focos de condensación ni nódulos sospechosos. Derrame pleural laminar a izquierda. no se identifica neumotórax ni neumomediastino. No se identifican lesiones óseas de aspecto agresivo. Enfisema de partes blandas de la pared torácica izquierda. Ascenso del hemidiafragma izquierdo.
Impresión: Examen sin evidencia de tromboembolismo pulmonar. Leve enfisema de partes blandas en la pared torácica izquierda. Atelectasias subsegmentarias basales bilaterales mayor izquierda. Derrame pleural laminar izquierdo.